TC de tórax
Hallazgos: Vía aérea principal permeable, con engrosamiento difuso de las paredes bronquiales. Secreciones en el lumen bronquial. Leve enfisema pulmonar paraseptal. Bronquiectasias varicosas focales en el segmento superior del lóbulo inferior derecho Densidades micronodulares en vidrio esmerilado periféricas mal definidas en los lóbulos superiores. No se observa nódulos de morfología sospechosa. Superficie pleural lisa, sin derrame. Grandes vasos mediastínicos permeables y de calibre conservado. Placas de ateroma predominantemente hipodensas aórticas y en troncos supraaórticos, una ulcerada en el segmento proximal de la arteria subclavia izquierda. Corazón de tamaño normal, no se observa derrame pericárdico. Linfonodos mediastínicos normales. Linfonodo hiliar derecho de 10 mm, inespecífico. No se observa lesiones óseas de aspecto agresivo. Cambios degenerativos en columna cervical inferior. Costilla cervical bilateral, a derecha articulada con el primer arco costal. Nódulo de aspecto quístico exofítico renal izquierdo de 20 mm.
Impresión: Enfisema pulmonar y signos de bronquiolitis respiratoria, posiblemente relacionados con el hábito tabáquico. Bronquiectasias en el lóbulo inferior derecho. Ateromatosis aórtica, con placa ulcerada en arteria subclavia izquierda proximal.